Informe de TC de tórax

Hallazgos:
Vía aérea principal permeable. No se observa focos de condensación ni nódulos pulmonares de carácter sospechoso. Bandas atelectásicas bibasales. No se observa derrame pleural. Grandes vasos mediastínicos permeables y de calibre normal. Corazón de tamaño normal, no se observa derrame pericárdico. Linfonodos hiliares bilaterales levemente aumentados de tamaño hasta 10 mm. Esqueleto torácico sin lesiones destructivas. Pequeños focos escleróticos en cuerpos vertebrales dorsolumbares, inespecíficos.

Impresión:
Pequeñas adenopatías hiliares.